TC de tórax

Hallazgos:
Vía aérea principal permeable. No se observan imágenes de condensación. Bandas atelectásicas en los lóbulos inferiores. Pequeños nódulos pulmonares subpleurales bilaterales de hasta 4 mm. No se observa derrame pleural ni neumotórax. Placa pleural calcificada en pleura-diafragmática derecha. Grandes vasos mediastínicos de calibre conservado. Corazón de tamaño normal. Leve cantidad de líquido pericárdico. Linfonodos mediastínicos de tamaño normal. Numerosas imágenes de predominio lítico, algunas de ellas expansivas que se distribuyen difusamente en la columna dorsolumbar, esternón, costillas y cintura escapular. Fracturas por aplastamientos vertebrales parciales en T7 y T9. Algunas fracturas costales antiguas bilaterales.

Impresión diagnóstica:
Placa pleural calcificada derecha. Infiltración difusa del esqueleto torácico de predominio lítico, compatible con compromiso neoplásico secundario (mieloma o metástasis).